Hallazgos:
No se observan defectos de llene en el árbol arterial pulmonar compatibles con trombos. Tronco de la arteria pulmonar de 24 mm de diámetro. Cámaras cardíacas de tamaño conservado con una relación del ventrículo derecho con el izquierdo menor a uno. Grandes vasos mediastínicos sin alteraciones. No se observan linfonodos mediastínicos aumentados de tamaño. Superficies pleurales y pericardio sin alteraciones. Árbol tráqueo-bronquial principal permeable. Se observan algunas atelectasias subsegmentarias bibasales. No se observa imágenes de condensación ni nódulos. No se observa derrame pleural. No se observan lesiones óseas traumáticas ni destructivas.

Impresión:
Examen sin evidencias de tromboembolismo pulmonar. Pequeñas atelectasias subsegmentarias bibasales.